Descripción de hallazgos:
Vía aérea principal permeable. Engrosamiento difuso de las paredes bronquiales y algunos tapones mucosos la vía aérea distal de los lóbulos inferiores. No se observa focos de condensación ni nódulos pulmonares sospechosos. Pequeños nódulos calcificados en la periferia del pulmón derecho, benignos. Moderado enfisema pulmonar de predominio centrolobulillar. No se observa derrame pleural. Grandes vasos mediastínicos de calibre conservado. Calcificaciones parietales aórticas. Corazón de tamaño normal. No se observa derrame pericárdico. Linfonodos mediastínicos e hiliares de tamaño normal. Esqueleto torácico sin lesiones destructivas.

Impresión:
Moderado enfisema pulmonar. Ateromatosis aórtica.